TC de tórax
Antecedentes clínicos: Control de neumonía. Masas abdominales. Se compara con tomografía del 20 de enero de 2020.
Hallazgos: Ha disminuido significativamente la condensación del lóbulo superior derecho, actualmente se observa aumento atenuación en vidrio esmerilado difuso en el LSD y opacidades lineales, residuales. No han aparecido otros focos de condensación. No se observan nódulos sospechosos. Pleura normal. Aorta de trayecto y calibre conservado. Arteria pulmonar de calibre normal. Corazón normal. Linfonodos mediastínicos e hiliares de tamaño normal. Esófago de grosor conservado. Estructura ósea sin lesiones destructivas o infiltrativas.
Impresión: Disminución significativa de la condensación pulmonar superior derecha.